Informe de TC de tórax
Hallazgos: Árbol traqueo-bronquial principal permeable, con algunas secreciones. Leve enfisema paraseptal y trazas de enfisema centrolobulillar. Focos de atenuación en vidrio esmerilado, parcheado, de predominio peribroncovascular y basal, de distribución bilateral y simétrica, se acompañan de retículo fino, algunas bronquiolectasias por tracción e imágenes lineales irregulares. No observo panalización. No se identifica focos de condensación ni nódulos sospechosos. Tampoco derrame pleural ni neumotórax. Corazón de tamaño normal. Grandes vasos mediastínicos de trayecto y calibre normales. No se observa linfonodos mediastínicos aumentados de tamaño. Esqueleto torácico sin lesiones destructivas. Aumento difuso de tamaño de la glándula tiroides. Cálculos en la vesícula biliar.
Impresión diagnóstica: Enfermedad pulmonar difusa con elementos de fibrosis, en contexto de enfermedad de base, con patrón sugerente de NSIP. Mínimo enfisema pulmonar. Bocio difuso. Colelitiasis.